Informe de TC de tórax
Hallazgos: Vía aérea principal permeable. Bronquio traqueal derecho para el segmento apical del lóbulo superior derecho. No se observa imágenes de condensación. Fina banda atelectásica basal izquierda. Algunos nodulos pulmonares derechos menores de 3 mm. No se observa derrame pleural. Grandes vasos mediastínicos de calibre conservado, con algunas placas de ateroma parietales aórticas. Corazón de tamaño normal. Linfonodos mediastínicos de tamaño normal. Fracturas de aspecto antiguo de arcos costales posteriores izquierdos múltiples.
Impresión diagnóstica: Pequeños nódulos pulmonares derechos de naturaleza indeterminada. Ateromatosis cálcica aórtica leve.